Tomografía computada de tórax
Hallazgos: Tráquea y bronquios permeables. Leve engrosamiento bronquial bilateral. No se observan focos de condensación o signos de enfermedad intersticial. Nódulo de 6 mm en el lóbulo inferior izquierdo (imagen de 214). Nódulo de 3 mm en el lóbulo superior izquierdo (imagen 138). Corazón de tamaño normal. Calcificaciones en la válvula aórtica. No se observan adenopatías hiliares o mediastínicas. Estructura ósea sin lesiones destructivas o infiltrativas. Vesícula de pequeño volumen con una calcificación que puede corresponder a un cálculo o calcificación de la pared.
Impresión: Sin hallazgos sugerentes de enfermedad pulmonar intersticial. Pequeños nódulos pulmonares izquierdos inespecíficos. Aterosclerosis aórtica y coronaria.